Informe de TC de tórax

Hallazgos:
Tráquea y bronquios: tráquea con morfología vaina de sable. Engrosamiento difuso de paredes bronquiales, mayor en los lóbulos inferiores y secreciones bronquiales. Parénquima: dos nódulos sólidos de 5 mm aproximadamente, uno en el segmento ápico-posterior del lóbulo superior izquierdo, con calcificaciones (imagen 37), y otro en el segmento anterior del lóbulo superior derecho (imagen 114), de aspecto indeterminado. Sin focos de condensación. Pleura normal. Arteria pulmonar de calibre normal. Aorta con placas de ateroma principalmente en el cayado y aorta descendente. Calcificaciones de las arterias coronarias. Corazón normal. Ganglios: Prevasculares levemente aumentados de tamaño de hasta 8 mm. Esófago: Hernia hiatal con el fondo gástrico en el tórax. Estructura ósea: Espondilosis dorsal. Pared torácica: Sin hallazgos.

Impresión diagnóstica:
Signos inflamatorios bronquiales. Pequeños nódulos pulmonares de aspecto indeterminado. Linfonodos mediastínicos levemente aumentados de tamaño. Enfermedad ateromatosa mixta de la aorta y arterias coronarias. Hernia hiatal.